Informe de TC de tórax

Hallazgos:
Árbol traqueobronquial principal permeables. No observo foco de condensación. Pequeños nódulos calcificados en el lóbulo inferior derecho, sin cambios. Nódulos pulmonares sólidos bilaterales, el mayor de ellos ubicados en el segmento lateral del lóbulo medio, de 6 mm ( imagen 159), todos sin cambios con respecto a estudio previo. No han aparecido nuevos nódulos. Superficie pleural sin alteraciones. Corazón de tamaño normal. No observo derrame pericárdico. Grandes vasos mediastínicos de calibre y trayecto normales. No se observa linfonodos mediastínicos aumentados de tamaño. No se observa lesiones óseas traumáticas ni infiltrativas evidentes. Placas de ateromas calcificadas aórticas.

Impresión:
Nódulos pulmonares bilaterales de naturaleza indeterminada, sin cambios. Ateromatosis aórtica.